TC DE TÓRAX

HALLAZGOS:
Se logra adecuado contraste a nivel de arteria pulmonar. Arteria pulmonar a nivel de la bifurcación de calibre normal (26 mm). Dilatación y defectos de llene centrales en las arterias para los segmentos superior y basal lateral del LID y en arteria lobar inferior izquierda con extensión a segmentos lingular y basales, compatibles con trombos. Corazón de tamaño normal, sin desviación de septo y con relación VD/VI menor a 1. Árbol tráqueo-bronquial principal permeable. Restantes vasos mediastínicos de trayecto y calibre normal. Placas de ateroma en aorta descendente. No se visualizan focos condensación ni nódulos pulmonares de tamaño significativo. No se observan adenopatías mediastínicas. Linfonodos cervicales inferiores izquierdos de hasta 13 mm. No se observa derrame pleural. Nódulo bien delimitado en el mediastino anterior, adyacente a la aurícula derecha, con densidad de líquido, que no realza con el medio de contraste, de 22 mm.-

IMPRESIÓN:
Trombembolismo pulmonar agudo bilateral sin signos de sobrecarga ventricular derecha. Nódulo quístico mediastínico derecho Linfonodos cervicales inferiores izquierdos levemente aumentados de tamaño.